Informe de TC de tórax

Descripción de hallazgos:
Árbol traqueo bronquial principal permeable. Pulmones adecuadamente insuflados, sin imágenes de condensación ni nódulos sospechosos. Pequeño nódulo de 3 mm en el segmento apical del lóbulo superior derecho (imagen 47), que ha permanecido estable en los distintos controles. Superficie pleural y pericardio sin alteraciones. Corazón de tamaño normal. Grandes vasos mediastínicos de trayecto y calibre normal. Linfonodos paratraqueal superior izquierdo y paracardíaco derecho descritos en exámenes previos han disminuido de 5 a 4 mm. Esqueleto torácico sin lesiones traumáticas ni destructivas. Persiste el aumento de tamaño difuso de la glándula tiroides. Resto sin cambios.

Impresión diagnóstica:
Examen sin cambios significativos.